Informe de TC de tórax
Hallazgos: Vía aérea central permeable. No han aparecido nódulos pulmonares ni focos de condensación. Bandas parenquimatosas bibasales sin cambios. No se observa derrame pleural. Corazón de tamaño normal, sin derrame pericárdico. Grandes vasos mediastínicos permeables, de trayecto calibre normales. Ateromatosis parcialmente calcificadas de la aorta. No identifico adenopatías mediastínicas ni axilares.
Impresión: Examen sin evidencias de diseminación al tórax. Ateromatosis aórtica.